Antecedentes clínicos de Ca tiroideo en control. Se dispone de tomografía computada previa del 19 octubre del 2017 y del 11 de julio del 2016 para comparar. Tráquea y bronquios de calibre normal, permeables. Múltiples nódulos pulmonares bilaterales que han permanecido estables en número y tamaño con respecto a control previo a modo de ejemplo un nódulo de 7 mm en lóbulo superior derecho (imagen 144), y un nódulo de 5 mm lóbulo inferior derecho (imagen 172). Rebordes pleurales lisos. Corazón de tamaño normal. Arteria pulmonar de calibre conservado. Aorta de calibre y trayecto normal, con placas de ateroma cálcicas en el cayado. Vena cava superior y tronco vasculares de calibres normales. No se han agregado adenopatías mediastínicas ni axilares. No se identifican lesiones óseas destructivas. Leves cambio degenerativo de la columna dorsal. Pequeña adenopatía en triángulos cervicales posteriores bilaterales inmediatamente supraclavicular, sin cambios.

Impresión:
Nódulos pulmonares de similar número y tamaño respecto a control previo. Pequeñas adenopatías cervicales posteriores bajas, de carácter inespecífico, sin cambios. Resto del examen sin variaciones significativas.